Tomografía computada de tórax

Hallazgos:
Tráquea y bronquios principales permeables. Pequeñas opacidades de relleno alveolar periféricas en el segmento posterior del lóbulo superior derecho inespecíficas. Derrame pleural bilateral, de mayor cuantía con respecto al examen previo, moderado a derecha y leves a izquierda, asociado a atelectasia parcial de ambos lóbulos inferiores. Corazón aumentado de tamaño. Pericardio sin alteraciones. Grandes vasos mediastínicos de calibre conservado, permeables. El tronco de la arteria pulmonar mide 25 mm. Vía venosa yugular derecha con su extremo en vena cava superior. No se identifican linfonodos mediastínicos aumentados de tamaño. No se identifica lesiones óseas destructivas.

Impresión diagnóstica:
Derrame pleural derecho, de mayor cuantía con respecto al examen previo. Leve derrame izquierdo. Atelectasia y condensación en ambos lóbulos inferiores. Opacidad de ocupación del espacio aéreo del segmento posterior del lóbulo superior derecho de menor cuantía, posiblemente un foco de contusión. Cardiomegalia.